Tomografía computada de tórax
Descripción de hallazgos: Árbol traqueobronquial principal permeable. Leve engrosamiento de la vía aérea periférica. No se observa foco de condensación. Se ha resuelto la opacidad en vidrio esmerilado del LII. Opacidad en vidrio esmerilado en el segmento posterior del LID de 9mm (Imagen 201), sin cambios. Nódulo pulmonar sólido de 3 mm (imagen 105) en el segmento anterior del LSD, sin cambios. Nódulo pulmonar de 4 mm (imagen231) en el segmento medial del LII, sin cambios. Pequeña opacidad peribronquiolar en vidrio esmerilado en el segmento apicoposterior del lóbulo superior derecho (imagen 146). Enfisema paraseptal bilateral moderado, con bula de 30 mm posteromedial en el LID, sin cambios. Engrosamiento parietal de 3 mm en un enfisema paraseptal del segmento posterior del lóbulo superior derecho (imagen 104), sin variaciones. Discretas opacidades reticulares subpleurales, de predominio basal. Superficies pleurales y pericardio sin alteraciones. Corazón de tamaño normal. Grandes vasos mediastínicos de trayecto y calibre conservados. Ateromatosis de vasos supraaórticos, aorta y arterias coronarias. No se observa adenopatías. Esqueleto óseo sin lesiones de aspecto infiltrativo.
Impresión diagnóstica: Resolución del nódulo subsólido en LII. Opacidad en vidrio esmerilado en LID, sin cambios. Nódulos pulmonares indeterminados bilaterales, sin cambios. Enfisema pulmonar moderado. Ateromatosis aortocoronaria.